Tomografía computada de tórax

Hallazgos:
Se obtuvo moderado contraste del territorio arterial pulmonar con la inyección de contraste endovenoso, leve artefacto de movimiento respiratorio de las bases pulmonares. No se encontró defectos de llenado que sugieran trombo. El tronco de la arteria pulmonar ha aumentado de calibre hasta 3,1 cm. El corazón globalmente aumentado de tamaño, si bien la relación de diámetro ventrículo derecho-ventrículo izquierdo es menor a uno. Pericardio fino. En el mediastino se observa adenopatías prevascular, paratraqueales inferiores en la región subcarinal e hilio pulmonar derecho, no confluentes. Aorta torácica de calibre normal. Múltiples áreas de relleno alveolar comprometiendo ambos lóbulos inferiores, y focos de vidrio esmerilado en lóbulo superior derecho y lóbulo medio. No observo derrame pleural ni pericárdico. Los cortes abdominales muestran Hepatoesplenomegalia.

Impresión:
Sin evidencias de tromboembolismo pulmonar. Los hallazgos descritos a nivel pulmonar son compatibles con neumonia organizada. Adenopatias mediastinicas. Hepatoesplenomegalia. Cardiomegalia.